Tomografía computada de tórax
Hallazgos: Vía aérea principal permeable, con algunas secreciones en el lumen de la tráquea. No se observa focos de condensación. La enfermedad pleural nodular metastásica asociada a derrame laminar impresiona estable, los nódulos de mayor tamaño están en el lóbulo superior derecho. No han aparecido otros nódulos. Algunos nódulos pulmonares, también estables, el mayor mide 11 mm sólido en el segmento basal anteromedial del lóbulo inferior izquierdo. Grandes vasos mediastínicos permeables. Corazón de tamaño normal, no se observa derrame pericárdico. No se observa adenopatías mediastínicas. Pequeñas adenopatías cervical inferior izquierda y retropectorales izquierdas sin cambios, de hasta 15 mm. Tampoco hay cambios en los linfonodos hiliares izquierdos. Reservorio de quimioterapia subcutáneo pectoral izquierdo, con extremo de catéter en vena braquiocefálica izquierda. Leve aumento de tamaño de la lesión lítica del cuerpo vertebral T8. Las restantes lesiones óseas líticas y escleróticas permanecen en general similares.
Impresión: Estabilidad de enfermedad metastásica pleural, pulmonar, ganglionar y ósea.